Tomografía computada de tórax

Descripción de hallazgos:
Aorta torácica permeable, sin imágenes parietales espontáneamente densas ni flap de disección. En su porción descendente proximal presenta una dilatación hasta 45 mm. Origen de los troncos supraaórticos, tronco celíaco y arteria mesentérica superior sin alteraciones. Las medidas de la raíz de la aorta: · Plano valvular: 29 mm. · Región sinusal: 33 mm. · Unión sino-tubular: 30 mm. · Aorta ascendente: 31 mm. Tronco de la arteria pulmonar de calibre normal, mide 29 mm. Corazón de tamaño conservado. Linfonodos mediastínicos levemente aumentados de tamaño. Linfonodos periesofágicos de hasta 4 mm. Vía aérea principal permeable. No se observan imágenes de condensación. No se observa derrame pleural ni neumotórax. Aumento de tamaño difuso de la glándula tiroides. Lesiones focales hepáticas hipodensas de contorno irregular, de naturaleza indeterminada. Linfonodos gastro-hepáticos y retroperitoneales levemente aumentados de tamaño. Calcificaciones esplénicas.

Impresión:
Aneurisma de aorta descendente torácica proximal. Lesiones focales hepáticas de naturaleza indeterminada. Se sugiere estudiar dirigidamente. Linfonodos mediastínicos, gastro-hepáticos y retroperitoneales levemente aumentados de tamaño. Bocio difuso.